Tomografía computada de tórax

Descripción de hallazgos:
Adecuado contraste a nivel de arteria pulmonar y ramas segmentarias. No se observa defectos de llene sugerentes de trombos. Tronco arterial pulmonar se encuentra dilatado, mide 33 mm de diámetro. El resto de los grandes vasos mediastínicos de trayecto y calibre normal. Cardiomegalia global. Relación VD/VI menor a 1. No se observa derrame pericárdico. Árbol tráqueo-bronquial principal permeable. Engrosamiento del intersticio axial y septal liso de predominio en las bases. Opacidades parcialmente definidas con atenuación en vidrio esmerilado en ambos lóbulos inferiores. Leve enfisema pulmonar paraseptal. No se identifica nódulos sospechosos. Moderado derrame pleural bilateral. No se identifica adenopatías mediastínica Fractura antigua del arco posterior de la octava costilla derecha. Cambios postquirúrgicos de by-pass gástrico. Ascitis perihepática y periesplénica.

Impresión:
Examen negativo para tromboembolismo pulmonar. Signos de congestión pulmonar. Dilatación del tronco de la arteria pulmonar. Cardiomegalia. Moderado derrame pleural bilateral. Ascitis leve.